INFORME DE TC DE TÓRAX
DESCRIPCIÓN DE HALLAZGOS: Catéter de quimioterapia situados en subcutáneo de region pectoral izquierda cuya línea venosa entra por subclavia izquierda y termina en vena cava superior. Árbol tráqueo-bronquial principal permeable. Grandes vasos mediastínicos de trayecto y calibre normal. Pulmones bien insuflados, sin sombras de condensación ni nódulos. En el segmento basal lateral del lobulo inferior derecho ha aparecido una densidad mal definida de 3 mm No se observa derrame pleural. No se observa linfonodos mediastínicos aumentados de tamaño. Corazón de tamaño normal.
IMPRESIÓN: Pequeña densidad focal de naturaleza indeterminada en el segmento basal lateral del lobulo inferior derecho.